TC de tórax

Hallazgos:
Válvula aórtica funcionalmente bicúspide por rafe entre los senos coronarios. Presenta velos engrosados, con calcificación en la valva posterior e izquierda. Presenta una score de calcio de 362,8 UA. La planimetría de la válvula en sístole máxima es de 1,3 cm². Anillo: 21 x 27 mm (perímetro: 75 mm; área: 436 mm²). Origen habitual de las arterias coronarias. La distancia de la coronaria izquierda desde el anillo es de 13 mm. Distancia desde CD es de 11 mm. - Seno de Valsalva.: 22 x 26 x 27 mm. (Diámetro máximo 32 mm) - Unión sino tubular: 25 x 28 mm. - Aorta tubular ascendente: 29 x 34 mm. - Aorta ascendente distal: 29 x 32 mm. - Cayado aórtico: 27 x 25 mm. - Istmo aórtico: 18 x 18 mm. - Aorta descendente proximal: 20 x 21 mm. - Aorta descendente supradiafragmática: 19 x 21 mm. Aorta torácica con leve ateromatosis. No se identifican flap de disección ni hematoma murales. Tronco braquiocefálico permeable, de calibre normal. Origen independiente de la arteria carótida común izquierda en el arco aórtico. Arterias subclavia derecha con diámetro mínimo de 5 mm. Arteria subclavia izquierda con diámetro mínimo de 4 mm. Aorta abdominal con diámetro mínimo de 9 mm. Presenta una placa vulnerable en situación infrarrenal posterior, sin estenosis significativas. Arterias renales únicas para cada riñón, ambas de fino calibre. Eje iliofemoral: Derecho: - Ilíaca común: Diámetro mínimo 5 mm - Ilíaca externa: Diámetro mínimo 4 mm - Femoral común derecha a nivel de cabeza femoral: Diámetro mínimo 5 mm Izquierdo: - Ilíaca común: Diámetro mínimo 5 mm - Femoral externa: Diámetro mínimo 4 mm - Femoral común izquierda a nivel de cabeza femoral: Diámetro mínimo de 4 mm. Cavidades cardíacas de tamaño conservado. No se identifica hipertrofia del VI, el septo mide 11 mm de espesor máximo en diástole. Fracción de eyección preservada, 69%. Tracto salida de amplitud normal. Como hallazgo incidental se observa: - Enfisema pulmonar centrolobulillar leve a moderado. Banda atelectásicas basales posteriores. - Bocio tiroideo multinodular. - Imágenes nodulares confluentes mediastino anterior, pueden corresponder a timo remanente. - Lesión hepática en segmento II de 33 mm que presenta realce nodular periférico discontinuo progresivo, impresiona un hemangioma. - Lesión pancreática quística de aproximadamente 7 mm, comunicada al conducto de Wirsung, puede corresponder a un IPMN de rama secundaria. - Quistes renales bilaterales.

Impresión diagnóstica:
Válvula aórtica funcionalmente bicúspide por un rafe entre velos derecho e izquierdo, tricomisural. Algunas calcificaciones en los velos y el anillo. Planimetría valvular de 1,3 cm². Ateromatosis aórtica con placa vulnerable infrarrenal. Ejes íleo femorales y subclavio de pequeño calibre. Enfisema pulmonar. Pequeña lesión quística pancreática de aspecto benigno.